Tomografía computada de tórax
Hallazgos: Tráquea y bronquios principales permeables. Engrosamiento parietal bronquial difuso, y patrón mosaico bilateral, mayor en lóbulos superiores. Nódulo sólido de 4 mm, de forma poligonal (imagen 111), de aspecto benigno. No se identifica derrame pleural ni pericárdico. Corazón de tamaño normal. Grandes vasos mediastínicos permeables y de calibre conservado. Extensa ateromatosis aórtica con placas principalmente blandas e irregulares. en el tercio distal de la aorta descendente torácica, se observa una ulceración de su lumen de hasta 12 mm de ancho, de mayr tamaño que en estudio previo. No se identifican linfonodos axilares, mediastínicos ni hiliares aumentadas de tamaño. Hemangiomas de los cuerpos vertebrales de D6, D7 y D10, sin cambios. Lesión hipodensa localizada en el tercio superior del cuerpo del esternón, de 13 mm, corticado, sin cambios con respecto al estudio previo. Glándula tiroides aumentada de tamaño de forma difusa.
Impresión diagnóstica: Examen sin evidencia de diseminación torácica. Signos de bronquiolitis constrictiva. Extensa ateromatosis aórtica con placas irregulares y ulceración en el tercio distal de la aorta torácica. Lesión hipodensa ósea en el cuerpo esternal corticada, inespecífica y sin cambios. Bocio difuso.